TC de tórax
Hallazgos: Árbol traqueo-bronquial principal permeable. Pulmones adecuadamente insuflados, sin imágenes de condensación ni nódulos. Escasas imágenes de vidrio esmerilado subpleural en los segmentos basales posteriores de ambos lóbulos inferiores que pueden estar en contexto de contusión pulmonar dado los antecedentes clínicos. Superficies pleurales y pericardio sin alteraciones. Corazón de tamaño normal. Grandes vasos mediastínicos de trayecto y calibre normales. No se observan linfonodos mediastínicos aumentados de tamaño. Esqueleto torácico sin lesiones. Pequeña hernia hiatal por deslizamiento. Aumento de densidad del tejido celular subcutáneo de curso descendente en la pared torácica anterior hallazgos sugerentes de lesión superficial por cinturón de seguridad. Circulación colateral torácica anterior y cervical probablemente debido a FAV (antecedente clínico).
Impresión diagnóstica: Los hallazgos descritos en el parénquima pulmonar son sugerentes de contusión pulmonar leve. Contusión de la pared torácica anterior.